HALLAZGOS: Extensos cambios fibróticos parenquimatosos pulmonares dados predominantemente por panal. Algunas opacidades en vidrio esmerilado en segmento apico-posterior de LSI, no visibles en TC previo. Tronco de arteria pulmonar mide 31 mm. Relación aorta ascendente/arteria pulmonar mayor a 1. Superficies pleurales y pericardio sin alteraciones. Corazón de tamaño normal. Placas cálcicas en vasos coronarios. Grandes vasos mediastínicos de trayecto y calibre normales. Ateromatosis de aorta y vasos supraaórticos. Linfonodos mediastínicos aumentados de tamaño, sin cambios significativos. No se observa linfonodos axilares ni cervicales inferiores aumentados de tamaño. Esqueleto torácico sin lesiones traumáticas ni infiltrativas evidentes. Cambios degenerativos de columna dorsal.
IMPRESIÓN DIAGNÓSTICA: Enfermedad pulmonar difusa fibrosante con patrón compatible con UIP. Opacidades en vidrio esmerilado en LSI ¿exacerbación? ¿infección? Ateromatosis aortocoronaria y de vasos supraaórticos.